TC de tórax
Hallazgos: Árbol traqueo-bronquial principal permeable. Engrosamiento bronquial difuso. No se observa focos de condensación ni nódulos pulmonares mayores de 5 mm. En el segmento basal posterior de lóbulo inferior derecho se observan dos pequeñas imágenes cistoídeas aéreas de hasta 16 mm de diámetro mayor, inespecíficas. Superficies pleurales y pericardio sin alteraciones. Corazón de tamaño normal. Calcificaciones en arterias coronarias. Grandes vasos mediastínicos de trayecto y calibre normales. No se observa linfonodos mediastínicos aumentados de tamaño. Esqueleto torácico sin lesiones infiltrativas evidentes. Espondilosis dorsal multisegmentaria..
Impresión: Tomografía computada de tórax sin signos de diseminación secundaria de primario conocido. Ateromatosis coronaria.